INFORME DE TC DE TÓRAX
HALLAZGOS: Árbol traqueo-bronquial principal permeable. Algunas secreciones en tráquea. Focos parcheados bilaterales de opacidades en vidrio esmerilado, de distribución predominante periférica y posterior. Focos de condensación y bandas parenquimatosas en ambas bases pulmonares de similar distribución. No se aprecian nódulos pulmonares sospechosos. Superficies pleurales y pericardio sin alteraciones. Corazón de tamaño normal. Grandes vasos mediastínicos de trayecto y calibre normales. No se observan linfonodos mediastínicos ni axilares aumentados de tamaño. Esqueleto torácico sin lesiones infiltrativas ni traumáticas.
IMPRESIÓN: Hallazgos altamente sospechosos de neumonía por COVID-19 en contexto epidemiológico actual.